TOMOGRAFÍA COMPUTADA DE TÓRAX
DESCRIPCIÓN DE HALLAZGOS: Vía aérea principal permeable. No se observa focos de condensación. Nódulo pulmonar mixto de bordes espiculados en el segmento medial del lóbulo medio, de 28 x 20 mm. Nódulo sólido subpleural de 6 mm en el segmento lateral del lóbulo medio (imagen 157). Nódulo de 3 mm en el segmento anterior de lóbulo superior izquierdo (imagen 83) y nódulo de 2 mm en el segmento lingular (imagen 122). Mínimo enfisema pulmonar paraseptal. Algunas opacidades lineales y reticulares subpleurales bilaterales de predominio basal, sin panalización. No se observa derrame pleural. Superficie pleural lisa. Grandes vasos mediastínicos permeables. La aorta ascendente mide 40 mm. Placas de ateroma parcialmente calcificadas parietales aórticas y en los troncos supraaórticos, estos últimos se encuentran elongados. Corazón de tamaño normal. No se observa derrame pericárdico. Linfonodos mediastínicos de tamaño normal. Tiroides heterogénea, con nódulos bilaterales, algunos calcificados. Calcificación puntiforme en la mama derecha. Esqueleto torácico sin lesiones infiltrativas. Fractura levemente impactada de aspecto reciente del séptimo arco costal lateral derecho.
IMPRESIÓN: Nódulo pulmonar del lóbulo medio, sospechoso de una lesión neoplásica. Leve enfisema pulmonar y algunos cambios fibróticos pulmonares. Ateromatosis aórtica. Leve dilatación de aorta ascendente. Nódulos tiroideos. Fractura costal derecha.